Hallazgos: Examen técnicamente adecuado, con buena opacificación de la arteria pulmonar y sus ramas. Se identifican defectos de llene periféricos algunos centrales y otros parcialmente recanalizados en la arteria pulmonar izquierda con extensión segmentaria hacia el lóbulo superior y arteria común para los segmentos basales izquierdos. A derecha, también existen defectos de llene, algunos centrales y otros periféricos en las ramas para el segmento apical del lóbulo superior, arteria para el lóbulo medio y en la arteria interlobar, con extensión a los segmentos basales. El tronco de la arteria pulmonar se encuentra dilatado, mide 31 mm de diámetro. Esto se asocia a dilatación de las ramas lobares y signos de sobrecarga de cámaras derechas, con relación VD/VI mayor a uno y rectificación del septo interventricular. Además, se identifican focos de condensación en cuña, periféricos, en los segmentos basal posterior y anterior del lóbulo inferior derecho, y segmento basal lateral del lóbulo inferior izquierdo. Discreto patrón de atenuación en mosaico, con disminución del calibre de los vasos en las porciones más hipodensas. Restantes grandes vasos mediastínicos sin alteraciones. Árbol traqueo-bronquial principal permeable. No se observan linfonodos mediastínicos aumentados de tamaño. Superficies pleurales y pericardio sin alteraciones. Esqueleto torácico sin lesiones traumáticas ni infiltrativas evidentes.
Impresión: Tromboembolismo pulmonar bilateral multisegmentario, observándose trombos de aspecto reciente y otros con signos de recanalización, asociado a patrón de atenuación en mosaico, lo que sugiere algún grado de cronicidad. Dilatación del tronco de la arteria pulmonar y sobrecarga de cámaras derechas, como signos sugerentes de hipertensión pulmonar secundaria. Focos de condensación periféricos y en cuña, compatibles con infartos pulmonares. *Nota: Se explica a paciente y su esposo, que deben acudir a médico tratante o a un servicio de urgencia a la brevedad.